Tomografía computada de tórax
Descripción de hallazgos: Grandes vasos de trayecto y calibre conservado. Aorta torácica de morfología normal, sin evidencias de disección. La aorta ascendente mide 36 mm y la aorta descendente mide 25 mm. Tronco supraaórticos permeables. Aorta abdominal de calibre conservado. Vascularización pulmonar normal, sin evidentes imágenes de tromboembolismo. Corazón de tamaño normal. Pericardio sin alteraciones. Linfonodos hiliares y mediastínicos normales. Tráquea y bronquios permeables, de calibre normal. Parénquima pulmonar de estructura conservada, sin focos de condensación o nódulos mayores de 3 mm.
Impresión: Examen sin hallazgos sugerentes de disección.